Hallazgos:
Árbol tráqueo-bronquial principal permeable. Pulmones bien insuflados, sin imágenes de condensación ni nódulos. Grandes vasos mediastínicos de calibre normal. No se observa derrame pleural ni pericárdico. No se observa linfonodos mediastínicos, hiliares ni parietales aumentados de tamaño. Corazón de tamaño normal. Estructura ósea sin hallazgos significativos.

Impresión:
Examen sin hallazgos patológicos.